Informe de TC de tórax
Hallazgos: Extensa condensación pulmonar izquierda, con respeto parcial del segmento superior del lóbulo inferior izquierdo. Condensación del aspecto central del lóbulo superior e inferior derecho, que con respecto a examen previo, ha aumentado significativamente. Imagen área ubicada en el segmento anterior del lóbulo inferior derecho. Persiste derrame pleural bilateral de leve cuantía. Calcificaciones en ambas pleuras parietales y de músculos pectorales menores. Árbol traqueo bronquial permeable. Tubo endotraqueal con su extremo distal a 2.3 cm. de la carina. Corazón de tamaño normal. Leve derrame pericárdico sin cambios significativos. Adenopatías pre-vasculares aumentadas de tamaño hasta 14 mm. Edema difuso del tejido subcutáneo y del tejido adiposo mediastínico.
Impresión: Extensa condensación bilateral mayor a izquierda, de mayor cuantía con respecto a examen previo. La imagen área del lóbulo inferior derecho pudiese corresponder a un pequeño foco de enfisema intersticial o a una bronquiectasia. Calcificación de músculos pectorales menores, en el contexto de miositis osificante, y del plano pleural bilateral.